INFORME DE TC DE TÓRAX
DESCRIPCIÓN DE HALLAZGOS: Examen técnicamente adecuado, con buena opacificación de la arteria pulmonar y sus ramas. No se observan defectos de llene endovasculares en el árbol arterial pulmonar compatibles con trombos. Tronco de la arteria pulmonar de 30 mm de diámetro. Relación VD/VI < 1. Ambos valores en rango normal. Grandes vasos mediastínicos de trayecto conservado. Ateromatosis cálcica aórtica, de troncos arteriales supraaórticos y de arterias coronarias. Adenopatía paraaórtica de 17 mm, paratraqueales inferiores de hasta 16 mm, Corazón aumentado de tamaño. Pericardio sin alteraciones. Leve derrame pleural bilateral, mayor a derecha. Árbol traqueo-bronquial principal permeable. Engrosamiento de septos interlobulillares de distribución difusa en ambos pulmones, asociado a áreas de vidrio esmerilado difusas de predominio en zonas dependientes, en el contexto de edema pulmonar. Leve enfisema centrilobulillar en ambos lóbulos superiores. Bula subpleural apical derecha de 10 mm. Esqueleto torácico sin lesiones.
IMPRESIÓN DIAGNÓSTICA: Examen sin evidencias de tromboembolismo pulmonar. Cardiomegalia. Signos de edema pulmonar. Leve derrame pleural bilateral, mayor a derecha. Ateromatosis cálcica aórtica, de troncos arteriales supraaórticos y de arterias coronarias.